TC de tórax
Hallazgos: Árbol tráqueo bronquial principal permeable. Sin imágenes de condensación. Algunos pequeños nódulos pulmonares bilaterales calcificados, benignos. Mínimo enfisema paraseptal. Superficies pleural y pericárdica sin alteraciones. Corazón de tamaño normal. Grandes vasos mediastínicos de calibre y trayecto normales. No se observan linfonodos mediastínicos aumentados de tamaño. Esqueleto torácico sin lesiones destructivas ni infiltrativas. Mastectomía izquierda.
Impresión: Examen sin evidencias de diseminación torácica.